ANTECEDENTES CLINICOS: Obs Neumonitis por hipersensibilidad .Antecedente de miocarditis eosinofilica. Tenue foco de atenuación en vidrio esmerilado en la periferia del lobulo superior derecho y algunos focos aislados en situación central. Foco de condensación en el lóbulo superior izquierdo, de distribución periférica y central, con áreas en vidrio esmerilado en el parénquima adyacente. Foco de condensación periférico en el segmento superior del lóbulo inferior izquierdo con extensión en banda hacia segmentos basales del lóbulo inferior. . Pequeños focos de condensación y áreas de retículo intra lobulillar de distribución peri bronco vascular en el lóbulo inferior derecho. El árbol traqueo bronquial principal se observa permeable. Derrame pleural izquierdo de moderado cuantía. El árbol traqueo bronquial principal se observa permeable. Las estructuras vasculares mediastínicas no presentan alteraciones. Corazón de tamaño normal. No observo linfonodos mediastínicos aumentados de tamaño.

Impresión:
Las alteraciones pulmonares descritas no son características de neumonitis por hipersensibiildad. Por el antecedente de miocarditis eosinofilica, parece más probable una neumonia eosinófila crónica. Otro diagnostico diferencial a considerar es una neumonia organizada.